Tomografía computada de tórax
Descripción de hallazgos: Vía aérea principal permeable. No se observa focos de condensación. No hay cambios significativos en el mínimo retículo bibasal y del lóbulo medio. No se observa panalización. Pequeño nódulo pulmonar subpleural de 3 mm en el segmento superior del lóbulo inferior derecho (imagen 172), sin cambios. No han aparecido otros nódulos pulmonares. Superficie pleural y pericardio sin alteraciones. Corazón de tamaño normal. Grandes vasos mediastínicos de trayecto y calibre normal. Placas de ateroma parcialmente calcificadas en arco aórtico y aorta descendente. No se observa linfonodos mediastínicos aumentados de tamaño. Reservorio de quimioterapia en región pectoral derecha con catéter con extremo distal insinuado en vena cava superior. Esqueleto torácico sin lesiones destructivas. Pequeña hernia hiatal por deslizamiento. Nódulos hipodensos tiroideos bilaterales
Impresión: Pequeño nódulo pulmonar del lóbulo inferior derecho, sin cambios. Mínimo retículo pulmonar bilateral, compatible con enfermedad intersticial inicial, sin cambios. Resto sin cambios significativos.